Tomografía computada de tórax
Hallazgos: Aorta torácica permeable, sin imágenes espontáneamente hiperdensas ni flap de disección, con algunas placas de ateroma parcialmente calcificadas, así como en arteria subclavia izquierda. Origen de los troncos supraaórticos permeables. Tronco de la arteria pulmonar de calibre normal. Corazón de tamaño conservado, con leve aumento de grosor de las paredes del ventrículo izquierdo. No se observa derrame pericárdico. Linfonodos paratraqueales superiores, paracardiacos derechos, prevasculares y periesofágicos de hasta 7 mm. Tráquea y bronquios fuentes permeables. Ascenso del hemidiafragma izquierdo. Condensación y atelectasia parcial del lóbulo inferior derecho, lóbulo superior izquierdo y de todo el lóbulo inferior izquierdo. Derrame pleural moderado a izquierda. No se observa neumotórax. Sonda enteral con extremo infradiafragmático.
Impresión diagnóstica: Condensación y atelectasia del lóbulo inferior derecho y parte del pulmón izquierdo. Derrame pleural izquierdo moderado. Linfonodos mediastínicos levemente aumentados de tamaño. Ateromatosis cálcica aórtica y de arteria subclavia izquierda.